TC de tórax

Hallazgos:
Árbol traqueo-bronquial principal permeable. Pulmones sin imágenes de condensación. Nódulos sólidos en lóbulo inferior izquierdo de 4 mm en el segmento superior (imagen 77) y otro de 5 mm en el segmento basal lateral (imagen 101) y de 5 mm en el segmento basal anterior del lóbulo inferior derecho (imagen 103). No se identifica derrame pleural ni neumotórax. Corazón de tamaño normal, sin derrame pericárdico. Calcificaciones coronarias. Grandes vasos mediastínicos de trayecto y calibre normales. No se observa calcificaciones en la aorta ascendente. No se observan linfonodos aumentados de tamaño. Esqueleto torácico sin lesiones infiltrativas ni traumáticas. Disminución difusa de la densidad hepática, compatible con esteatosis.

Impresión:
Pequeños nódulos pulmonares en lóbulos inferiores, indeterminados. Ateromatosis coronaria.